INFORME DE TC DE TÓRAX
DESCRIPCIÓN DE HALLAZGOS: Examen con artefacto de movimiento. Se logra adecuado contraste a nivel de arteria pulmonar y sus ramas segmentarias. No se observan defectos de llene en el árbol arterial pulmonar compatibles con trombos. Dilatación del tronco de la arteria pulmonar mide 47 mm de diámetro. Corazón aumentado de tamaño, sin desviación del septo y con relación VD/VI menor a 1. Pericardio sin alteraciones. Resto de los grandes vasos mediastínicos de trayecto y calibre normal. Algunas palcas ateromatosas calcificadas en aorta descendente. Árbol traqueo-bronquial principal permeable. Pulmones hipoinsuflados con patrón en mosaico de perfusión bilateral y disminución brusca de calibre de las ramas de las arterias pulmonares posterior a la bifurcación de sus ramas principales, sin cambios significativos respecto a examen previo No se observan condensaciones ni derrame pleural. Linfonodos mediastínicos de tamaño conservado.
IMPRESIÓN DIAGNÓSTICA: Examen sin evidencias de tromboembolismo pulmonar. Signos de hipertensión pulmonar, sin cambios respecto a examen previo Cardiomegalia..